HALLAZGOS: Tráquea y bronquios permeables. Abundantes secreciones bronquiales con oclusión parcial del bronquio intermedio, lóbulo medio y lóbulo inferior izquierdo. Han aparecido extensas condensaciones en ambos lóbulos inferiores, que compromete los segmentos basales y parcialmente los segmentos superiores con aumento del componente atelectásico a derecha. Algunas opacidades en vidrio esmerilado en segmento posterior del lóbulo superior derecho. Banda atelectásica en segmento anterior del lóbulo superior derecho. Se ha reexpendido la atelectasia parcial del lóbulo medio descrita previamente. No se observa derrame pleural. Corazón y grandes vasos normales. Leve cantidad de líquido pericárdico. Linfonodos hiliares derechos, aumentados de tamaño. Engrosamiento parietal esofágico de aspecto neoplásico ya conocido, con prótesis esofágica que impresiona estar sin complicaciones. Proximal a ésta se observa un segmento esofágico estenótico de 27 mm de longitud con una pequeña colección aérea de 12 mm de diámetro mayor ubicada anterior a la prótesis, sin evidencias de diseminación al resto del mediastino que impresiona corresponder a parte del tumor necrosado o a pequeña perforación cubierta. Esqueleto torácico sin alteraciones. En cortes abdominales se observa gastrostomía sin alteraciones.
IMPRESIÓN: Control de instalación de prótesis en esófago con engrosamiento neoplásico ya conocido. Condensaciones en lóbulos inferiores bilaterales. Adenopatías hiliares derechas de aspecto reactivo. Pequeña banda atelectásica en lóbulo superior derecho. Leve derrame pericárdico.